INFORME DE TC DE TÓRAX
HALLAZGOS: Vía aérea principal permeable. No se observa focos de condensación. El nódulo sólido lobulado del segmento superior del lóbulo inferior izquierdo ha aumentado de 7 a 8 mm. No han aparecido nuevos nódulos. No se observa derrame pleural. Vasos del mediastino sin alteraciones. Corazón de tamaño normal. Reservorio subcutáneo pectoral derecho con catéter con extremo distal en aurícula derecha. Linfonodos mediastínicos de tamaño normal. Esqueleto torácico sin lesiones destructivas.
IMPRESIÓN: Nódulo pulmonar izquierdo de mayor tamaño que en examen previo.